TOMOGRAFÍA COMPUTADA DE TÓRAX

DESCRIPCIÓN DE HALLAZGOS:
Árbol traqueo-bronquial principal permeable. Pulmones adecuadamente insuflados, sin imágenes de condensación. Nódulo sólido de 10.5 mm de contorno algo irregular, de baja densidad, en el segmento basal posterior del lóbulo inferior izquierdo. Nódulos y micronódulos poco definidos en vidrio esmerilado centrolobulillares bilaterales, de predominio en lóbulos superiores. Atelectasias subsegmentarias bibasales. Superficies pleurales y pericardio sin alteraciones. Corazón de tamaño normal. Ateromatosis de arterias coronarias. Aumento de calibre del tronco pulmonar hasta 33 mm. Restantes vasos mediastínicos de trayecto y calibre normales. No se observa linfonodos mediastínicos aumentados de tamaño. Tiroides de aspecto normal. Esqueleto torácico sin lesiones traumáticas ni infiltrativas evidentes. Catéter central derecho con extremo distal en vena cava superior.

IMPRESIÓN DIAGNÓSTICA:
Nódulo pulmonar izquierdo de naturaleza indeterminada. Nódulos centrolobulillares bilaterales, inespecíficos. En ausencia de clínica infecciosa, pueden estar en contexto de bronquiolitis folicular o ser secundarios a patología de base. Ateromatosis de arterias coronarias. Aumento de calibre del tronco arteria pulmonar.